Descripción de hallazgos: Tubo endotraqueal con extremo distal a 4 mm de la carina. Engrosamiento peribronquial y marcado septal liso, mayor hacia las bases, asociado a áreas de atenuación en vidrio esmerilado parcheado y algunos focos de relleno alveolar de predominio central. Trazas de enfisema pulmonar centrolobulillar. Leve derrame pleural bilateral, asociado a atelectasias. Corazón aumentado de tamaño. Calcificaciones coronarias y algunas en el plano valvular aórtico. Mínimo líquido pericárdico. Grandes vasos mediastínicos de trayecto y calibre normales. Calcificaciones en el arco aórtico, aorta descendente y vasos supraaórticos. No se observan linfonodos mediastínicos aumentados de tamaño. Esqueleto torácico sin lesiones destructivas. Fracturas antiguas de los 9no y 11mo arcos costales posteriores a derecha y del 4to al 8vo arcos costales laterales a izquierda. Densidad nodular mamaria izquierda de 14 mm.
Impresión diagnóstica: Tubo endotraqueal bajo. Signos de edema pulmonar. Trazas de enfisema pulmonar centrolobulillar. Leve derrame pleural bilateral. Ateromatosis aortocoronaria y de vasos supraaórticos. Fracturas costales antiguas bilaterales.